Tomografía computada de tórax

Hallazgos:
Vía aérea principal permeable. No se observa focos de condensación ni nódulos pulmonares de carácter sospechoso. Retículo periférico pulmonar bilateral, con discreto predominio basal, sin bronquiolectasias por tracción ni panalización. No se observa derrame pleural. Grandes vasos mediastínicos permeables y de calibre conservado. Corazón de tamaño normal. No se observa derrame pericárdico. No se identificaron adenopatías. Linfonodo calcificado hiliar izquierdo. Sin lesiones óseas de carácter agresivo.

Impresión:
Signos de enfermedad pulmonar difusa con patrón indeterminado para UIP.